Tomografía computada de tórax

Hallazgos:
Árbol traqueo-bronquial principal permeable. Pulmones sin imágenes de condensación ni nódulos sospechosos. Atelectasia subsegmentaria pasiva de los segmentos posterior y lateral del LII. Leve derrame pleural izquierdo. Pericardio sin alteraciones. Corazón de tamaño normal. Ateromatosis cálcica la arteria coronaria izquierda y descendente anterior. Grandes vasos mediastínicos de trayecto y calibre normales. Placas ateromatosas parcialmente calcificadas que no determinan estenosis significativa del arco aórtico, aorta descendente y principales vasos supra aórticos. No se observan adenopatías mediastínicas. Esqueleto torácico sin lesiones. Catéter venoso yugular derecho con extremo distal en el tercio inferior de la vena cava superior.

Impresión:
Leve derrame pleural izquierdo. Atelectasias subsegmentarias basales posterior y lateral del LII. Ateromatosis cálcica aortica, de vasos supraaórticos y coronarios.